Informe de TC de tórax

Antecedentes:
Nódulos pulmonares.

Hallazgos:
Tráquea y bronquios permeables, de calibre conservado. Parénquima pulmonar sin focos de condensación ni nódulos sospechosos. Pequeña opacidad nodular periférica de 6 mm en el lóbulo medio, de aspecto benigno. Banda atelectásica subsegmentaria basal izquierda. Vidrio esmerilado periosteofítico en el lóbulo inferior derecho. Superficies pleurales normales, sin derrame. Grandes vasos del mediastino de trayecto y calibre conservado. Placas de ateroma en la pared aórtica. Prótesis valvular aórtica. Tronco de la arteria pulmonar de calibre conservado. Corazón, prominencia del VI. Aumento de densidad del tejido adiposo en mediastino secundario cambios quirúrgicos. No se observan colecciones. No se observan linfonodos hiliares o mediastínicos aumentados de tamaño. No se identifican lesiones óseas destructivas. Suturas metálicas esternales.

Impresión diagnóstica:
Sin evidencia de nódulos pulmonares sospechosos. Opacidad nodular en el lóbulo medio de aspecto benigno. Atelectasia subsegmentaria basal izquierda. Cambios quirúrgicos en el mediastino.